TC de tórax
Hallazgos: Se obtiene contraste adecuado de la arteria pulmonar y sus ramas. El tronco de la arteria pulmonar se observa de calibre normal. No se observa defectos de llene sugerentes de trombos. Imágenes de fibrosis cortical en ambos lóbulos inferiores. No se observa foco de condensación. No se observa derrame pleural. El árbol traqueo bronquial principal se observa permeable. Cámara cardíaca de tamaño normal. Relación ventrículo derecho, ventrículo izquierdo menor a 1.
Impresión: Examen negativo para tromboembolismo pulmonar. Enfermedad pulmonar con fibrosis cortical en ambos lóbulos inferiores.